Informe de TC de tórax
Antecedentes clínicos: Disnea. ¿Atelectasia lingular? Tabaco (-)
Descripción de hallazgos: Árbol traqueo traqueobronquial permeable. No se identifica foco de condensación, ni nódulos sospechosos. Bandas atelectásicas en segmentos basales de ambos lóbulos inferiores, lóbulo medio y língula, con bronquios permeables. No se identifica derrame pleural ni pericárdico. Grandes vasos mediastínicos sin alteraciones. Algunas placas ateromatosas aórticas. Corazón de tamaño normal. No se identifica adenopatías mediastínicas ni hiliares.
Impresión: Múltiples bandas atelectásicas de predominio basal.